TC de tórax

Descripción de hallazgos:
Árbol traqueo-bronquial principal permeable. Atelectasias subsegmentarias bibasales. No se observan focos de condensación ni nódulos. Superficies pleurales y pericardio sin alteraciones. Corazón de tamaño normal. Grandes vasos mediastínicos de trayecto y calibre normales. No se observan linfonodos mediastínicos aumentados de tamaño. Fractura de la porción lateral del noveno arco costal derecho.

Impresión diagnóstica:
Fractura de la porción lateral del noveno arco costal derecho, sin desplazamiento significativo. Atelectasias subsegmentarias bibasales.